Informe de TC de tórax

Hallazgos:
Árbol tráqueo bronquial principal permeable. No se observan signos de condensación ni nódulos. Engrosamiento pleural de predominio superior bilateral asociado a cambios fibrosos subpleurales bilaterales mayores en los ápices. No se observa derrame pleural ni pericárdico. Corazón de tamaño normal. No se observa linfonodos mediastínicos aumentados de tamaño, algunos linfonodos cervicales prominentes. No se observa lesiones óseas traumáticas ni destructivas.

Impresión diagnóstica:
Cambios fibrosos apicales bilaterales y engrosamiento pleural. En el diagnóstico diferencial cabe mencionar una fibroelastosis pleuropulmonar inicial.